Tomografía computada de tórax

Hallazgos:
El nódulo del lóbulo inferior derecho mide de 13 mm de diámetro mayor, con realce menor a 15 UH luego de la administración de contraste. Árbol tráqueo-bronquial principal permeable. Grandes vasos mediastínicos de trayecto y calibre normal. No se observa derrame pleural. No se observa linfonodos mediastínicos aumentados de tamaño. Corazón de tamaño normal. Dos pequeños quistes hepáticos.

Impresión:
Nodulo pulmonar solitario que cumple con criterios de benignidad, por su patrón de enriquecimiento con el contraste y por ausencia de crecimiento en más de dos años.